Tomografía computada de tórax

Hallazgos:
Árbol tráqueo-bronquial principal permeable. Grandes vasos mediastínicos de trayecto y calibre normal. Calcificaciones parietales aórticas y en relación a válvula aórtica y arterias coronarias. El tronco de la arteria pulmonar mide 32 mm. Pulmones bien insuflados, sin imágenes de condensación. Leve enfisema paraseptal y centrolobulillar. Patrón reticular bilateral periférico asociado a aumento de densidad en vidrio esmerilado y algunas bronquiectasias por tracción de predominio en la región media en inferior. En ambos pulmones se observan pequeñas opacidades pulmonares menores de 3 mm Nódulos subpleurales menores a 4 mm, compatible con linfonodos intrapulmonares. No se observa derrame pleural. No se observa linfonodos mediastínicos aumentados de tamaño. Corazón de tamaño normal.

Impresión:
Pequeñas opacidades nodulares bilaterales, más probablemente benignas. Leve enfisema paraseptal y centrolobulillar. Signos de enfermedad pulmonar intersticial sin características de UIP, con algunos elementos de fibrosis. Aterosclerosis aórtica y coronaria. Leve aumento de calibre del tronco de la arteria pulmonar.